DESCRIPCIÓN DE HALLAZGOS: Se obtiene adecuado contraste de su arteria pulmonar y sus ramas. El tronco de la arteria pulmonar mide 2,6 cm de diámetro. La relación VD/VI es de 1 Se observa múltiples defectos de llene, a derecha en la arteria del lóbulo superior y sus ramas, arteria del lóbulo medio y sus ramas, arteria del segmento superior del lóbulo inferior y basales del lóbulo inferior. A izquierda, en la arteria del segmento anterior del lóbulo superior y desde el origen de las arterias basales del lóbulo inferior. El parénquima pulmonar presenta tenue patrón en mosaico, sin identificarse áreas de condensación ni derrame pleural. Árbol bronquial principal permeable. Aorta de calibre normal.
IMPRESIÓN: Extenso tromboembolismo pulmonar bilateral, con signos de sobrecarga del ventrículo derecho.